Descripción de hallazgos:
Árbol traqueo-bronquial principal permeable. Engrosamiento bronquial difuso leve. Bronquio traqueal para el lóbulo superior derecho como variante anatómica. Leve cantidad secreciones traqueo bronquiales. Pulmones sin imágenes de condensación. No se observan nódulos pulmonares de aspecto sospechoso. Nódulo subpleural en lóbulo superior derecho, parcialmente calcificado de 5 mm (imagen 127). Opacidades atelectásicas lineales en segmento anterior del lóbulo superior derecho, lóbulo medio, língula y ambos lóbulos inferiores. Superficies pleurales y pericardio sin alteraciones. Corazón aumentado de tamaño a expensas de cavidades izquierdas. Calcificaciones en el plano valvular aórtico. Placas ateromatosas calcificadas aórticas, en algunos troncos supraaórticos y en vasos coronarios. Tronco de la arteria pulmonar dilatada, mide 34 mm de diámetro. No se observan linfonodos mediastínicos aumentados de tamaño. Algunos linfonodos cervicales bajos bilaterales de hasta 9 mm. Esqueleto torácico sin lesiones infiltrativas evidentes. Pequeña hernia hiatal por deslizamiento. Alambres de esternotomía alineados y continuos. Cambios postquirúrgicos con alambres de esternotomía alineados y continuos, calcificaciones y material radio denso en el plano interventricular.

Impresión:
Algunos cambios inflamatorios de la vía aérea. Ateromatosis cálcica aortocoronaria y de vasos supraaórticos. Pequeña hernia hiatal.